TOMOGRAFÍA COMPUTADA DE TÓRAX
DESCRIPCIÓN DE HALLAZGOS: Árbol traqueo-bronquial principal permeable. No se identifica imágenes de condensación. Persiste la pequeña opacidad peribronquiolar del segmento superior de lóbulo inferior izquierdo, sin cambios (imagen 176). Trazas de enfisema pulmonar. Superficies pleurales y pericardio sin alteraciones. Corazón de tamaño normal. Grandes vasos mediastínicos de calibre y trayecto conservado. Ateromatosis parcialmente calcificada de la aorta y vasos supra aórticos. Adenopatía paraaórtica baja de 10 mm (imagen 271) no evidente en estudio previo. Esqueleto torácico sin lesiones óseas traumáticas ni destructivas evidentes. Espondilosis dorsal multisegmentaria. Reservorio de quimioterapia sobre el pectoral derecho con extremo distal del catéter sin variaciones de posición. Nódulos tiroideos hipodensos sin variaciones. Calcificación puntiforme en el plano dermo-epidérmico de la región mamaria derecha.
IMPRESIÓN: Adenopatía paraaórtica, no evidente en estudio previo.